Descripción de hallazgos:
Árbol tráqueo-bronquial principal permeable. Tubo endotraqueal ubicado a 18 mm de la carina, en situación baja. Extensas condensaciones bilaterales de distribución difusa, predominantemente posterior, simétricas con algunas áreas de vidrio esmerilado. No se observa engrosamiento septal. Derrame pleural derecho leve. Pericardio sin alteraciones. Grandes vasos mediastínicos de trayecto y calibre normal. El tronco de la arteria pulmonar mide 27 mm. Corazón de tamaño normal. No se observa linfonodos mediastínicos aumentados de tamaño. Mínimo neumomediastino, posiblemente contexto postquirúrgico. Cambios degenerativos de la columna dorsal. Sin lesiones de carácter agresivo. Catéteres venosos centrales derecho e izquierdo con extremos distales en vena cava superior y aurícula derecha respectivamente.

Impresión diagnóstica:
Condensaciones difusas bilaterales, probablemente en contexto de SDRA. Leve derrame pleural derecho. Tubo endotraqueal en situación baja.